TC DE TÓRAX

HALLAZGOS:
Artefacto de movimiento respiratorio hacia las bases, que disminuye la calidad de imagen. Vía aérea principal permeable. Atelectasia parcial de los lóbulos inferiores, mayor a derecha y, en menor medida, de lóbulo medio y língula. No se observa focos de condensación ni nódulos pulmonares de carácter sospechoso. Nódulo calcificado en el lóbulo superior derecho, benigno. Derrame pleural laminar bilateral. Tiroides aumentada de tamaño. Grandes vasos mediastínicos permeables y de calibre conservado. Escasas calcificaciones parietales de la aorta ascendente. Corazón tamaño normal. Calcificaciones en los velos de la válvula aórtica. No se observa derrame pericárdico. No se identifican adenopatías. Fractura por aplastamiento y esclerosis de los cuerpos vertebrales de T11 y T12, con leve alteración del alineamiento del muro posterior vertebral.

IMPRESIÓN DIAGNÓSTICA:
Atelectasias bibasales. Derrame pleural laminar bilateral. Ateromatosis aórtica. Bocio difuso. Fracturas vertebrales dorsales inferiores.